INFORME DE TC DE TÓRAX

DESCRIPCIÓN DE HALLAZGOS:
Vía aérea principal permeable. Se observan algunos septos engrosados y escasas áreas parcheadas en vidrio esmerilado con engrosamiento del intersticio peribroncovascular compatible con edema intersticial pulmonar. No se observan nódulos pulmonares. Condensación y atelectasia bibasales secundario a la presencia de moderado derrame pleural bilateral. Superficies pleurales sin alteraciones. Grandes vasos mediastínicos de trayecto y calibre normales. Enfermedad ateromatosa parcialmente calcificada aórtica de vasos supraaórticos, de arteria coronaria derecha, arteria descendente anterior, arteria circunfleja. Corazón aumentado de tamaño. Leve derrame pericárdico. Algunos linfonodos aumentados de tamaño cervicales inferiores, en ventana aortopulmonar, prevasculares, paratraqueales, subcarinales, retrocrurales, miden hasta 16 mm a nivel paratraqueal. En cortes abdominales se observa hígado pequeño de contornos nodulares con engrosamiento de las cisuras y aumento relativo de tamaño del lóbulo hepático izquierdo respecto al derecho, asociado a leve cantidad de ascitis visualizada en estos cortes. También se visualizan múltiples adenopatías en ligamento gastrohepático y hepato-duodenal e interaortocavas.

IMPRESIÓN:
Signos de edema pulmonar intersticial. Condensación y atelectasias bibasales. Moderado derrame pleural bilateral. Cardiomegalia. Ateromatosis cálcica aortocoronaria. Linfonodos mediastinicos aumentados de tamaño. Leve derrame pericárdico. Signos de daño hepático crónico.